Hallazgos: Examen técnicamente adecuado, con buena opacificación de la arteria pulmonar y sus ramas. No se observan defectos de llene en el árbol arterial pulmonar compatibles con trombos. Corazón aumentado de tamaño, con relación VD/VI < 1. Gruesas calcificaciones del anillo valvular mitral. Pericardio sin alteraciones. Tronco de la arteria pulmonar dilatado, mide 36 mm de diámetro. Las ramas arteriales parenquimatosas se observan prominentes y tortuosas, que se asocia a un patrón de atenuación en mosaico del parénquima pulmonar. Engrosamiento septal, principalmente hacia ambos ápices y hacia ambas bases, y del intersticio peribroncovascular, con algunos pequeños focos de relleno alveolar, especialmente en el LSD y lóbulo medio. Leve derrame pleural bilateral, de densidad líquida, sin signos de loculación. No se observan linfonodos mediastínicos mayores a 10 mm. Árbol traqueo-bronquial principal permeable. Esqueleto torácico sin lesiones traumáticas ni infiltrativas evidentes.
Impresión: Examen sin evidencias de tromboembolismo pulmonar. Signos de hipertensión pulmonar. Signos de edema intersticial. Leve derrame pleural bilateral.